TC de tórax

Descripción de hallazgos:
Árbol tráqueo-bronquial principal permeable. Engrosamiento difuso de las paredes bronquiales. Ha aumentado la extensión de las áreas de vidrio esmerilado, predominantemente peribroncovascular, de mayor compromiso hacia los lóbulos inferiores y a derecha. Esto se asocia a algunas áreas de relleno alveolar y engrosamiento septal y del intersticio axial, también mayores a derecha. Nódulos pulmonares bilaterales, han aumentado en tamaño y número. Los de mayor tamaño hasta 19 mm (imágenes 198, 224, 157, 173, 234), algunos con broncograma aéreo. También destaca la aparición de un nódulo subsólido en el lóbulo superior izquierdo de 16 mm (imagen 138). Enfisema pulmonar paraseptal y centrolobulillar bilateral moderado. No se observa derrame pleural. Pericardio sin alteraciones. Corazón de tamaño normal. Grandes vasos mediastínicos de trayecto y calibre normales. Ateromatosis cálcica aortica y vasos supraaorticos. Adenopatías cervical inferior derecha, paratraqueales inferiores izquierdas e hiliares izquierdas de hasta 13 mm, no visibles en estudio previo. Reservorio subcutáneo en región pectoral izquierda con extremo distal en vena innominada. Lesiones osteolíticas en cuerpos vertebrales cervicales medios e inferiores, con leve acuñamiento y retrolistesis de C5.

Impresión diagnóstica:
Nódulos pulmonares bilaterales compatibles con implantes secundarios, de mayor número y tamaño. Mayor extensión del compromiso intersticio alveolar pulmonar, especialmente a derecha, que podría estar en contexto de cuadro inflamatorio sobreagregado o corresponder a progresión de la enfermedad (linfangitis). Adenopatías cervical inferior derecha, mediastínicas e hiliares izquierdas. Lesiones osteolíticas cervicales inferiores, que pueden ser de origen secundario. Enfisema pulmonar. Ateromatosis cálcica aorto-coronaria y vasos supraaorticos.